Hallazgos: Vía aérea principal permeable. No se observa focos de condensación. Persiste sin cambios una pequeña imagen quística aérea de 7 mm en el segmento medial del lóbulo medio y los varios nodulillos pulmonares bilaterales de hasta 5 mm, la mayoría periféricos. No han aparecido nódulos sospechosos. No se observa derrame pleural. Grandes vasos mediastínicos permeables. Aumento de calibre de la aorta ascendente, mide 43 mm. Placas de ateroma calcificadas parietales aórticas escasas. Leve dilatación de arterias bronquiales desde la aorta descendente proximal hasta 3 mm, se dirigen fundamentalmente al hilio pulmonar derecho. Corazón de tamaño normal. No se observa derrame pericárdico. No se observa adenopatías mediastínicas. Reservorio subcutáneo pectoral derecho, con extremo distal de catéter en vena cava superior. No se observa lesiones óseas destructivas o traumáticas. Pequeña imagen hipodensa de bordes escleróticos en el tercer arco costal anterior izquierdo, de aspecto no agresivo y sin cambios.
Impresión: Pequeños nódulos pulmonares bilaterales de naturaleza indeterminada, sin cambios. Dilatación de aorta ascendente. Ateromatosis aórtica.